Tomografía computada de tórax
Descripción de hallazgos: Tráquea y bronquios principales permeables. Persiste compromiso pulmonar difuso caracterizado por opacidad en vidrio esmerilado de distribución parcheada preferente en lóbulos superiores, con algunos nodulos centrolobulillares, sin áreas de panalización, asociado a pequeños focos de enfisema centro lobulillar de lóbulos superiores Persiste opacidad nodular periférica del segmento lateral del lóbulo inferior derecho, sin variación significativa. Respecto a control previo el compromiso pulmonar descrito ha disminuido de levemente y no se han agregado nuevas áreas de compromiso. En el mediastino no se observa variaciones significativas, persistiendo múltiples adenopatías paratraqueales inferiores subcarinales. No hay derrame pleural ni pericárdico. Aorta y arteria pulmonar de calibre normal. Corazón de tamaño normal.
Impresión: Control de enfermedad pulmonar difusa con menor compromiso que en control previo, por sus características cabe plantear la posibilidad de neumonitis por hipersensibilidad.